Tomografía computada de tórax

Hallazgos:
Traquea y bronquios principales permeables y de calibre normal. No se observan nódulos pulmonares. Banda lineal de aspecto atelectásico basal izquierdo. Grandes vasos de configuración y calibre conservados. Corazón de tamaño normal. No se observa linfonodos hiliares o mediastínicos aumentados de tamaño.

Impresión:
Examen sin hallazgos sugerentes de diseminación secundaria intratorácica.